Informe de TC de tórax
Hallazgos: Árbol traqueo-bronquial principal permeable. Algunas bronquiectasias quísticas en segmentos basal posterior y basal medial del lóbulo inferior derecho. Engrosamiento parietal bronquial central leve. Atenuación en mosaico bilateral pulmonar, con signos de atrapamiento aéreo. Nódulo subsólido de 5 mm (Imagen 88) en el segmento posterior del LSD; varios nódulos paracisurales derechos de hasta 7 mm, pequeño nódulo de 3 mm en el segmento lateral del lóbulo medio (imagen 169) y en el segmento basal posterior del lóbulo inferior derecho (imagen 225). Superficie pleural lisa, no se identifica derrame pleural. Corazón de tamaño normal. Leve cantidad de líquido pericárdico. Grandes vasos mediastínicos permeables. Aorta con algunas calcificaciones parietales. Adenopatías mediastínicas paratraqueales inferiores, hiliares derechas, paraaórticas, paraesofágicas, paracardíacas izquierdas, prevertebrales y subcarinal de hasta 14 mm. Adenopatías axilares izquierdas de hasta 24 mm en su eje mayor y cervicales inferiores izquierdas hasta 12 mm. Esqueleto torácico con múltiples lesiones mixtas descritas en detalle en examen dirigido contemporáneo. Engrosamiento del plano dermoepidérmico de la mama izquierda y de los septos linfáticos subcutáneos, con tejido mamario de bordes irregulares y aumento de atenuación del tejido adiposo circundante, asociado a pérdida de los márgenes del músculo pectoral subyacente, compatible con el diagnóstico de referencia.
Impresión: Pequeños nódulos pulmonares sólidos y subsólidos bilaterales, de naturaleza indeterminada. Múltiples adenopatías mediastínicas y axilares izquierdas. Lesiones óseas mixtas difusas, compatibles con compromiso metastásico de primario conocido. Bronquiectasias del lóbulo inferior derecho y signos de enfermedad de la vía aérea pequeña (bronquiolitis constrictiva).